Informe de TC de tórax

Hallazgos:
Tráquea y bronquios permeables, de calibre conservado. Engrosamiento reticular intralobulillar, asociado a áreas con densidad en vidrio esmerilado, con bronquiestasias y bronquiolectasias por tracción de distribución periférica predominantes en ambos lóbulos inferiores, mayor a derecha, panalización basal bilateral leve. Enfisema centrolobulillar mayor en las regiones superiores. Algunas opacidades de relleno alveolar peribronquial en el LSD y aumento de atenuación en vidrio esmerilado en el lóbulo medio, con pequeñas opacidades peribronquiales. No se observan nódulos pulmonares mayores a 4mm. No se observa derrame pleural. Mínimo derrame pericárdico. Grandes vasos mediastínicos de calibre normales. Con calcificaciones parietales aórticas y de troncos supra aórticos. Corazón de tamaño normal. Calcificaciones coronarias. Marcapaso subcutáneo pectoral derecho con su extremo distal en ventrículo derecho. Linfonodos paratraqueales inferiores izquierdos aumentados de tamaño, miden hasta 12 mm. Esqueleto torácico sin lesiones destructivas. Hernia diafragmática por deslizamiento, con parte del fondo gastrico intratorácico. Quistes renales derechos.

Impresión:
Enfermedad pulmonar intersticial con patrón de posible UIP. Enfisema pulmonar centrolobulillar. Opacidades de relleno alveolar y vidrio esmerilado derecho, considerar infección concomitante. Hernia hiatal por deslizamiento